TC DE TÓRAX
HALLAZGOS: Árbol traqueo-bronquial principal permeable. Engrosamiento de las paredes bronquiales bilaterales. No se observan focos de condensación. Nódulo pulmonar de 9 mm en segmento basal lateral del lóbulo inferior izquierdo (imagen 233), sin cambios respecto a estudio previo. Moderado enfisema centrolobulillar y paraseptal, de predominio en lóbulos superiores. Placas pleurales izquierdas, algunas parcialmente calcificadas. No se observa derrame pleural. Pericardio sin alteraciones. Corazón de tamaño normal. Calcificación de arterias coronarias. Grandes vasos mediastínicos de trayecto y calibre normales. Ateromatosis cálcica aórtica y de troncos supraaórticos. No se observa linfoma mediastínicos aumentados de tamaño. Esqueleto torácico sin lesiones traumáticas ni destructivas.
IMPRESIÓN: Signos inflamatorios bronquiales. Moderado enfisema pulmonar. Nódulo pulmonar izquierdo de naturaleza indeterminada, sin cambios respecto a estudio previo. Placas pleurales izquierdas. Ateromatosis aorto- coronaria.